TC de tórax
Descripción de hallazgos: Tráquea y bronquios permeables, de calibre conservado. Leve engrosamiento bronquial bilateral. Opacidades de aspecto atelectásico basal posterior bilateral. Derrame pleural marginal derecho. No se observan focos de condensación, masas o nódulos sospechosos. Grandes vasos del mediastino de trayecto y calibre conservado. Corazón de tamaño normal. Pericardio sin alteraciones. Linfonodos hiliares y mediastínicos de tamaño normal. Fractura de la séptima costilla derecha en su aspecto antero-lateral.
Impresión: Examen sin hallazgos sugerentes de enfermedad neoplásica en el tórax. Atelectasias basales posteriores bilaterales. Mínimo derrame pleural derecho. Fractura costal derecha reciente.